TC de tórax
Hallazgos: Examen técnicamente limitado, observando adecuada opacificación de la arteria pulmonar y hasta sus ramas principales. En este contexto no se observan defectos de llene categóricos compatibles con trombos en el árbol arterial pulmonar evaluable. Falta de opacificación gradual de ramas segmentarias del campo pulmonar derecho y de ramas subsegmentarias bilaterales, que impresionan por bajo flujo. Tronco de la arteria pulmonar de 34 mm de diámetro. Corazón aumentado de tamaño con dilatación ambas aurículas. Relación VD/VI < 1. Calcificaciones en vasos coronarios, en el plano valvular aórtico y del anillo mitral. Aorta ascendente levemente aumentada de calibre, mide hasta 41mm. Moderada cantidad de calcificaciones parietales aórticas y en vasos supraaórticos, con placas de mayor tamaño en aorta abdominal. No se observan linfonodos mediastínicos mayores de 10 mm. Pericardio fino. Leve a moderado derrame pleural derecho, de densidad líquida. Condensación de aspecto atelectásico de segmentos basales del lóbulo inferior derecho y en lóbulo medio. También se identifican atelectasias en banda en lóbulos superior derecho, língula y base pulmonar izquierda. Árbol traqueo-bronquial principal permeable. Pulmones hipoinsuflados y con artefacto de movimiento. No se identifican nódulos pulmonares mayores de 5 mm. Discreto engrosamiento de los septos y del plano cisural, que pueden traducir congestión pulmonar. Esqueleto torácico sin lesiones infiltrativas evidentes. Secuelas de fracturas bilaterales de arcos costales anteriores. Cambios degenerativos en columna con fracturas por aplastamiento de cuerpos vertebrales de T9 y L1. Cambios de aspecto edematoso de las partes blandas de la pared toracoabdominal posterior. Elementos de sutura en el plano de la glándula mamaria derecha.
Impresión diagnóstica: Defectos de llene gradual en ramas segmentarias y subsegmentarias de la arteria pulmonar, mayores en el campo pulmonar derecho, posiblemente por defecto de flujo, no identificando imágenes categóricas de tromboembolismo pulmonar. Cardiomegalia con dilatación biauricular. Signos de congestión pulmonar. Dilatación del tronco de la arteria pulmonar. Derrame pleural derecho, con atelectasia parcial del lóbulo inferior ipsilateral. Leve dilatación de la aorta ascendente y ateromatosis aortocoronaria y de vasos supraaórticos. Fracturas antiguas costales bilaterales y por aplastamiento de cuerpos vertebrales.